TC de tórax

Hallazgos:
Árbol tráqueo-bronquial principal permeable. Extenso derrame pleural derecho, con condensación y atelectásica global del lóbulo inferior derecho. No se observa engrosamiento pleural ni signos de loculación. Bandas atelectásicas en lóbulo medio y lingula. Areas en vidrio esmerilado en relación a segmento anterior del lóbulo superior derecho y segmento lingular. Áreas de enfisema paraseptal y centrolobulillar, de predominio en segmento superior del lóbulo inferior izquierdo. No se observa linfonodos mediastínicos aumentados de tamaño. Corazón aumentado de tamaño. Derrame pericardico leve. Grandes vasos mediastínicos de trayecto normal. El tronco de la arteria pulmonar alcanza los 40 mm. La aorta ascendente mide 33 mm y descendente 25 mm.

Impresión:
Extenso derrame pleural derecho, con atelectasia pasiva y condensación del lóbulo inferior derecho. Focos de atenuación en vidrio esmerilado, que pudieran estar dentro del contexto de proceso infeccioso en evolución. Enfisema paraseptal y centrolobulillar de predominio en segmento superior de LII. Miocardiopatía dilatada con signos de hipertensión pulmonar.